Hallazgos: Vía aérea principal permeable. Pequeñas imágenes nodulares de 3 y 2 mm en segmento basal posterior y superior del LID (imágenes 230 y 142 respectivamente). No se identifican focos de condensación. Superficies pleurales y pericardio sin alteraciones. Corazón de tamaño normal. Grandes vasos mediastínicos de trayecto y calibre normales. No se observan linfonodos mediastínicos aumentados de tamaño. No se identifica lesiones óseas traumáticas ni destructivas.
Impresión diagnóstica: Pequeños nódulos derechos, indeterminados.